Descripción de hallazgos:
Árbol traqueo-bronquial principal permeable. Moderado enfisema centrolobulillar y paraseptal bilateral de predominio en lóbulos superiores, con bulas de hasta 4 cm. No se observan imágenes de condensación. Pequeños nódulos calcificados a derecha. Superficies pleurales y pericardio sin alteraciones. Corazón aumentado de tamaño en el VI, con adelgazamiento de la pared lateral e inferior con aspecto de secuela isquémica. Grandes vasos mediastínicos de trayecto y calibre normales. El tronco de arteria pulmonar mide 29mm, aorta ascendente 35 mm y descendente 30 mm. Ateromatosis calcificada aortica, supraaórtica y coronaria. Se observan adenopatías mediastínicas, a nivel paratraqueal inferior y superior, aórticas, subcarinales e hiliares, la mayor paratraqueal inferior de 20 mm. Esqueleto torácico sin lesiones óseas destructivas.

Impresión diagnóstica:
Adenopatías mediastínicas. Enfisema pulmonar. Ateromatosis aórtica y coronaria. Infarto miocárdico antiguo